Tomografía computada de tórax

Hallazgos:
Árbol traqueo-bronquial principal permeable. No se observan imagenes de condensación. Pequeños nódulos sólidos adosados paracisural de 6 mm y subpleural de 5 mm en el lóbulo medio (imagen 197) y en el lóbulo superior derecho (imagen 148) respectivamente, que pueden corresponder a la linfonodos intrapulmonares. Quiste pulmonar aislado en el lóbulo superior derecho de 5 mm. No se identifica derrame pleural. Pericardio sin alteraciones Corazón de tamaño normal. Leve dilatación de la aorta en su porción ascendente, que alcanza un calibre máximo de 42 mm. Placas ateromatosas hipodensas aórticas con escasas calcificaciones en arco y porción descendente. Tronco de la arteria pulmonar mide 20 mm. Los restantes grandes vasos mediastínicos son de calibre y trayecto conservados. No se aprecian linfonodos mediastínicos aumentados de tamaño. Esqueleto torácico sin lesiones traumáticas ni infiltrativas evidentes.

Impresión diagnóstica:
Ateromatosis aórtica y leve dilatación aneurismática de la aorta ascendente.